Tomografía computada de tórax

Descripción de hallazgos:
Pulmones hipoinsuflados y artefacto por movimiento respiratorio. Vía aérea principal permeable. No se observan focos de condensación. Derrame pleural bilateral moderado, mayor a izquierda, con lóculo intracisural derecho de 35 mm. Atelectasia total del lóbulo inferior izquierdo, y parcial del lóbulo inferior contralateral y língula. Corazón aumentado de tamaño. Ateromatosis coronaria. Leve derrame pericárdico. Dilatación del tronco de la arteria pulmonar, mide 39 mm. Resto de grandes vasos mediastínicos de calibre normal. Ateromatosis aórtica y de vasos supraaórticos. No se identifican linfonodos mayores de 10 mm. Esqueleto torácico sin lesiones de características agresivas. Contornos óseos costales parcialmente evaluables por movimiento respiratorio.Cambios degenerativos toracolumbares. Lisis de la plataforma superior de L3. Hernia hiatal, con ascenso del fondo y cuerpo gástricos al tórax, asociados a una malrotación órgano-axial. Hígado de contorno levemente nodular. Colecistolitiasis. Nódulo suprarrenal izquierdo de 12 mm y 9 UH. Ascitis leve. Edema del tejido celular subcutáneo.

Impresión:
Derrame pleural bilateral moderado, mayor izquierda y con un lóculo intracisural derecho. Atelectasias pasivas total del lóbulo inferior izquierdo y parcial del lóbulo inferior contralateral y língula. Cardiomegalia. Leve derrame pericárdico. Ateromatosis aortocoronaria y vasos supraaórticos. Dilatación del tronco arteria pulmonar, inespecífico. Hernia hiatal, con ascenso del fondo y cuerpo gástricos al tórax, asociados a una malrotación órgano-axial. Algunos signos de daño hepático crónico. Colecistolitiasis. Adenoma suprarrenal izquierdo. Ascitis leve.